DESCRIPCIÓN DE HALLAZGOS:
Árbol tráqueo bronquial principal permeable. Parénquima pulmonar persisten signos de compromiso difuso con patrón de enfisema asociado a fibrosis. Se han hecho evidentes un nódulo de 6.7 mm en el segmento apical del lóbulo superior y un nódulo de 3,3 cm periférico basal lateral del lóbulo inferior izquierdo. Aumento difuso de la densidad asociado a opacidades intersticiales peri bronco vasculares comprometiendo del lóbulo inferior derecho, que puede estar en contexto de linfangitis. Voluminosas adenopatías del hilio pulmonar derecho, región subcarinal paratraqueal inferior. Aorta pulmonares y paratraqueales superiores, confluentes, no evidentes en estudio previo. Aorta torácica de calibre normal, con abundante ateromatosis. Puentes aorto coronarios permeables. Corazón de tamaño normal. Arteria pulmonar de calibre conservado. Derrame pleural derecho de moderada cuantía. Adenopatías subpleurales a derecha. En la aorta abdominal se encuentra un área de disección con un Flap grueso, por lo que impresiona de aspecto crónico de la aorta por debajo de la emergencia de la arteria mesentérica superior.

IMPRESIÓN:
Control de Ca pulmonar con signos de progresión de la enfermedad, caracterizada por lesiones secundarias pulmonares. Adenopatías mediastínicas. Derrame pleural derecho. Disección de aspecto crónica de la aorta abdominal.